TC DE TÓRAX

HALLAZGOS:
Se evidencia catéter venoso yugular derecho, con extremo distal en vena cava superior. Tubo endotraqueal a 4,8 cm de la carina. Árbol traqueo bronquial principal permeable. Se observa condensación pulmonar periférica basal posterior derecha de aspecto atelectásico. Opacidades en banda basal izquierda de aspecto atelectásico. No se evidencian signos de derrame pleural ni neumotórax. Pequeña placa pleural calcificada posterior derecha a nivel para vertebral. Grandes vasos mediastínicos de calibre y trayecto conservado, evidenciándose placas de ateroma calcificado a nivel aórtico algunas de las cuales presentan observación central a nivel de aorta descendente. Pequeñas calcificación a nivel del anillo valvular aórtico. Calcificación en arteria coronaria descendente anterior. Impresiona existir aumento de volumen del ventrículo derecho con una relación VD- VI mayor a 1. Leve cantidad de enfisema subcutáneo a nivel cervical. No se observan adenopatías mediastínicas ni hiliares.

IMPRESIÓN:
Atelectasias pulmonares bibasales mayor a derecha. Calcificaciones pleurales derechas. Considerara exposición a asbesto. Ateromatosis cálcica aórtica con ulceración de placa en la aorta descendente. Calcificación en anillo valvular aórtico y en arterias coronarias. Aumento de volumen del ventrículo derecho. Leve cantidad de enfisema subcutáneo cervical.